TC de tórax
Hallazgos: Tráquea y bronquios principales permeables. Opacidad nodular en el segmento apical del lóbulo superior derecho de 10 mm de diámetro mayor, de bordes bien definidos, parcialmente lobulado, sin calcificaciones en su espesor. No se identifican otros nódulos mayores 5 mm. En segmento superior del lóbulo inferior izquierdo se identifica una lesión excavada con nivel hidroaéreo, de 70 x 81 x 81 mm en sus diámetros anteroposterior, transverso y longitudinal respectivamente, sin cambios significativos con respecto estudio previo. Contacta ampliamente la pleura parietal hacia posterior, sin compromiso de la pared toracica y aorta descendente y cuerpos vertebrales hacia medial. Determina un foco de condensación periférica en este mismo lóbulo. Áreas parcheadas de vidrio esmerilado de predominio en lóbulos inferiores y a izquierda adyacentes a absceso descrito, que impresionan en contexto inflamatorio infeccioso. Enfisema centrolobulillar y paraseptal. No se observa derrame pleural. Arteria pulmonar de calibre conservado. Dilatación aneurismática del cayado aórtico alcanza hasta 32 mm. La aorta descendente de mide 30 mm. Dilatación auricular izquierda. Calcificaciones parietales del arco, porción torácica y abdominal de la aorta y de vasos supraaórticos. Dilatación de vena ácigos de 14 mm proxima a su desembocadura de la vena cava. Pericardio sin alteraciones. Linfonodo subcarinal de 10 mm. Adenopatías hiliares izquierdas de estructura heterogénea. No hay imagen evidente de estenosis vascular a este nivel. Esqueleto torácico sin lesiones óseas de aspecto agresivo. En las porciones visibles del abdomen se identifican tres lesiones quísticas hepáticas, la mayor de ellas de 9 mm en el segmento VIII.
Impresión: Control de lesión excavada (absceso) del lóbulo inferior izquierdo sin cambios significativos. Adenopatías hiliares izquierdas. Opacidad nodular superior derecha inespecífica. Enfisema pulmonar.